INFORME DE TC DE TÓRAX
HALLAZGOS: Tráquea y bronquios principales permeables. El pulmón izquierdo se observa colapsado, destacando múltiples bronquiectasias en su espesor y granulomas calcificados. El pulmón derecho presenta una hiperinsuflación compensatoria, observándose múltiples opacidades lineales de predominio apical, asociado a tracción del hilio y presencia de granulomas calcificados. No se identifica focos de condensación. Todos estos hallazgos parecen ser de etiología secuelar de un proceso granulomatoso antiguo. En el pulmón colapsado se destaca un área de mayor realce que mide aproximadamente 35 mm de diámetro y que impresiona localizado en el remanente singular. Leve derrame pleural a izquierda. Linfonodos mediastínicos aumentados de tamaño, miden hasta 17 mm de diámetro y en estrecha relación con el campo pulmonar izquierdo colapsado. Corazón de tamaño conservado, desplazado a izquierda, sin evidencias de derrame pericárdico. Aorta y sus principales ramas permeables, con algunas placas de ateroma calcificadas en su pared. Marcada dilatación del tronco de la arteria pulmonar, midiendo hasta 40 mm de diámetro. Extenso neumoperitoneo que se extiende a través del hiato diafragmático hacia el mediastino, disecando el plano periaórtico hasta inmediatamente por debajo del arco aórtico. Vesícula distendida, de pared fina y con un calcificado de 24 mm de diámetro en su interior.
IMPRESIÓN DIAGNÓSTICA: Extenso neumoperitoneo asociado a neumomediastino. Los hallazgos descritos en relación al pulmón izquierdo corresponden a compromiso de aspecto residual, de aspecto secuelar de proceso granulomatoso antiguo. El área de realce descrita a nivel de língula es de aspecto inespecífico, sin poder descartar de que se trate de un proceso tumoral a este nivel. Derrame pleural izquierdo de leve cuantía. Signos de hipertensión pulmonar. Colelitiasis.